Informe de TC de tórax
Hallazgos: Traqueostomía, bien posicionada, algunas secreciones en el lumen de la tráquea distal y bronquios principales. Atelectasia completa de los lóbulos inferiores.Se ha resuelto el foco de relleno alveolar del lóbulo inferior derecho. No se observa neumotórax ni signos de congestión en el parénquima pulmonar. Derrame pleural derecho moderado, con densidad de liquido, sin signos de loculación. Leve derrame pleural izquierdo, ya no es visible el lóculo anterior y superior, el bolsillo de mayor tamaño ahora está libre en el receso posterobasal del espacio pleural. Leve engrosamiento y realce de las hojas pleurales izquierdas. Tubos de drenaje pleural izquierdos con extremos en la región paramediastínica superior anterior y posterior y en el receso posterior basal. Grandes vasos mediastínicos permeables. Corazón sin cambios, no se observa derrame pericárdico. El líquido periaórtico descendente no muestra variaciones significativas de cuantía. Tampoco hay cambios en la morfología del lumen de la aorta descendente ni signos de extravasación del medio de contraste. Signos de edema de partes blandas toracoabdominales izquierdas, material de sutura en relación a la solución de continuidad descrita en estudio previo. No se observa adenopatías. Sonda enteral avanzada a abdomen, se ha retirado el catéter yugular derecho. Defecto diafragmático posteromedial izquierdo, con ascenso de tejido adiposo omental al tórax. Resto sin cambios significativos.